Tomografía computada de tórax

Hallazgos:
Se logra buena opacificación de la arteria pulmonar y sus ramas. Dilatación y defectos de llene centrales en rama lobar superior derecha con extensión a ramas segmentarias, en ramas segmentarias del LID, língula y del LII, con extensión a ramas subsegmentarias, compatibles con trombos. El tronco de la arteria pulmonar mide 27 mm, pero con leve dilatación de sus ramas principales. Corazón de tamaño normal. Relación VD / VI menor a 1, sin desviación septal. No se observa derrame pericárdico. El resto de los grandes vasos mediastínicos son de calibre y trayecto conservados. Linfonodos mediastínicos prevasculares, paresofágicos y paracardiacos bilaterales aumentados de tamaño hasta 16 mm en la región prevasculares. Árbol tráqueo bronquial principal permeable. Algunas áreas de enfisema paraseptal y centrolobulillar de predominio apical. Bandas atelectásicas bibasales, en lóbulo medio y língula. Pequeño nódulo de 5 mm parcialmente calcificado en el segmento basal posterior derecho. No se observa derrame pleural. Esqueleto óseo torácico sin lesiones destructivas.

Impresión:
Tromboembolismo pulmonar lobar derecho, segmentario y subsegmentario bilateral de aspecto agudo, sin signos de sobrecarga ventricular derecha. Linfadenopatías mediastínicas. Enfisema pulmonar leve. Nódulo pulmonar derecho, de aspecto inespecífico.